TOMOGRAFÍA COMPUTADA DE TÓRAX

HALLAZGOS:
Árbol traqueobronquial principal permeable. Opacidades reticulares bilaterales de distribución subpleural, sin gradiente ápico basal. Pequeños focos pleuropulmonares en los lóbulos superiores, con escasas bronquiolectasias por tracción. Foco de opacidades centrolobulillares en vidrio esmerilado agrupadas en el LSD, asociadas a imágenes de impactación mucosa en bronquios subsegmentarios adyacentes. Trazas de enfisema centrolobulillar en el LID. Foco de atenuación en vidrio esmerilado en el segmento apicoposterior del LSI, con pequeña area de mayor densidad. Nódulo pulmonar sólido de 7 mm en segmento apicoposterior del LSI (imagen 57), otro de 5 mm en el segmento anterior del LSD (imagen 118) y de 5 mm en el lóbulo medio (imagen 166). Extensa area de menor densidad en segmento basal anterior y medio del LID con escasos elementos vasculares. No se observa derrame pleural. Grandes vasos mediastínicos de trayecto y calibre normales. Ateromatosis cálcica de vasos supraaórticos y aorta. Corazón de tamaño normal, sin derrame pericárdico. No se observan adenopatías en el mediastino. Esqueleto óseo torácico sin lesiones de aspecto agresivo. Lesiones hipodensas hepáticas (4), de aspecto quístico.

IMPRESIÓN DIAGNÓSTICA:
Focos pleuropulmonares en ambos lobulos superiores con escasos elementos de fibrosis ¿Fibroelastosis pleuropulmonar?. Hacia las bases se observa enfermedad pulmonar difusa con predominio de retículo, con patrón indeterminado. Foco de atenuación en vidrio esmerilado en LSI y densidades centrolobulillares agrupadas en LSD, de aspecto inflamatorio (controlar). Nódulos pulmonares sólidos bilaterales, de naturaleza indeterminada.